TC DE TÓRAX
ANTECEDENTES: Trauma contuso de tórax, fractura de clavícula derecha.
HALLAZGOS: Vía aérea principal permeable. Leve neumotórax derecho. Foco de condensación, con áreas de menor densidad que compromete gran parte del lóbulo inferior derecho. Otros focos de relleno alveolar más pequeños periféricos en el lóbulo inferior izquierdo, língula y segmento posterior del lóbulo superior derecho. No se observa derrame pleural. Grandes vasos mediastínicos de calibre normal. Corazón de tamaño normal, no se observa derrame pericárdico, tampoco adenopatías. Fractura conminuta del tercio medio de la clavícula derecha. Aumento de volumen y densidad de los músculos subclavio y trapecio derechos. Fracturas del 1º al 7º arcos costales, del tercero hacia caudal cabalgadas y al menos cuatro costillas con fractura de los arcos anterior y posterior. Fractura no desplazada del 11º arco posterior derecho y fracturas desplazadas de algunas apófisis espinosas dorsales medias e inferiores. Moderado enfisema de partes blandas dorsal superior y de la pared torácica a derecha. Nódulo calcificado axilar izquierdo. Costilla cervical izquierda, como variante anatómica.
IMPRESIÓN: Leve neumotórax derecho. Focos de condensación bilaterales, con mayor compromiso del lóbulo inferior derecho, compatibles con focos de contusión - hemorragia pulmonar. Fractura conminuta de clavícula derecha y fracturas costales derechas, constituyendo tórax volante. Fracturas de apófisis espinosas dorsales. Hematoma muscular subclavio y del trapecio derecho.